Informe de TC de tórax

Descripción de hallazgos:
Árbol traqueo-bronquial principal permeable. Nódulo de 4 mm en segmento basal lateral del LID (Imagen 232) y otro de 3 mm en el lóbulo medio (imagen 172) Superficies pleurales y pericardio sin alteraciones. Corazón de tamaño normal. Grandes vasos mediastínicos de trayecto y calibre normales. No se observan linfonodos mediastínicos aumentados de tamaño.

Impresión diagnóstica:
Pequeños nódulos pulmonares de naturaleza indeterminada.